Hallazgos:
Se observa una prótesis en aorta ascendente que esta rodeada por moderada cantidad líquido y escasa cantidad de gas en la región superior. No se observan imágenes de disección aórtica en este control. En los troncos supraaórticos se visualiza disección de la arteria subclavia y carótida común, con hematoma intramural en la región superior de la carótida derecha. La carótida común izquierda se observa un hematoma intramural y un pequeño lumen falso. En la región retroesternal se observa una colección líquida alargada en relación a los cables epicárdico. Suturas metálicas esternales. Vascularización pulmonar normal, sin evidencias de defectos de llene. El tronco de la arteria pulmonar es de calibre normal. Corazón de tamaño normal. La relación ventrículo derecho-ventrículo izquierdo es menor de 1. Moderado derrame pleural bilateral y condensación atelectásica en ambos lóbulos inferiores. En la región supraclavicular derecha se visualiza una colección líquida de 5.8 x 2.4 cm, bien delimitada, sin refuerzo periférico, luego del uso de contraste endovenoso y que se relaciona íntimamente con la región posterior del músculo esternocleidomastoideo.

Impresión diagnóstica:
Disección aórtica tipo A operada, sin evidencias de filtración. Cambios quirúrgicos en el mediastino. No se observan hallazgos sugerentes de trombo-embolismo pulmonar. Moderado derrame pleural bilateral y condensación atelectásica en los lóbulos inferiores. Colección supraclavicular derecha.